TC de tórax

Descripción de hallazgos:
Árbol traqueo-bronquial principal permeable. Pulmones adecuadamente insuflados, sin imágenes de condensación. Nódulo sólido de 4 mm, en LSD (imagen 77). Pequeño engrosamiento pleural calcificado que produce bronquiolectasia por tracción en la cara anterior del lóbulo medio, de aspecto residual. Pericardio sin alteraciones. Corazón de tamaño normal. Grandes vasos mediastínicos de trayecto y calibre normales. No se observan linfonodos hiliares o mediastínicos aumentados de tamaño. Esqueleto torácico sin lesiones traumáticas ni infiltrativas evidentes.

Impresión diagnóstica:
Pequeño nódulo pulmonar derecho inespecífico.